Tomografía computada de tórax
Hallazgos: Tráquea y bronquios principales permeables. Pulmones poco insuflados, en el lóbulo inferior izquierdo hay un foco periférico de relleno alveolar. Tapones mucosos en bronquios distales de ambos lóbulos inferiores. Engrosamiento liso difuso de los septos interlobulillares, y el intersticio axial de predominio basal. Derrame pleural bilateral, de leve cuantía. Edema difuso del tejido subcutáneo, y tejido adiposo mediastínico, poliadenopatía mediastínica prevascular, paratraqueal y subcarinal no confluentes. Sonda enteral por esófago torácico con extremo distal a nivel gástrico. No se demostró lesiones óseas destructivas. Calcificación severa de arterias coronarias, calcificación moderada del arco aórtico y aorta ascendente. La arteria pulmonar tiene un diámetro de 30 mm, no se observa defectos centrales. Corazón y difusamente aumentado de tamaño. Vía venosa subclavia izquierda con extremo distal en aurícula derecha.
Impresión diagnóstica: Pequeño foco de condensación basal izquierdo. Signos de edema pulmonar intersticial. Leve derrame pleural bilateral, edema difuso del tejido celular subcutáneo. Poliadenopatías mediastínicas posiblemente reactivas. Cardiomegalia. Ateromatosis cálcica aortocoronaria.